TC DE TÓRAX
HALLAZGOS: Proceso inflamatorio supurativo de articulación esternoclavicular derecha, asociado a burbujas de gas, inclusive intraóseas, y fenómenos de osteólisis del extremo clavicular, hay extenso aumento de volumen y colecciones hidroaéreas de las partes blandas periarticulares y del plano de los pectorales a derecha. Derrame pleural bilateral de moderada cuantía asociada a atelectasia pasiva compresiva de lóbulos inferiores. Corazón de tamaño normal, calcificación parcial del anillo mitral. Moderada calcificación de arterias coronarias. Aorta torácica de calibre normal, ateromatosis cálcica severa del arco aórtico. Troncos supraaórticos de calibre normal, permeables. Ambas venas subclavias y yugulares internas se observan permeables al igual que la vena cava superior. Vía aérea central permeable, evaluación del parénquima pulmonar limitada por artefacto de movimiento respiratorio, en estas condiciones no se reconoce focos de consolidación, existiendo atelectasia pasiva con bronquios permeables de ambos lóbulos inferiores.
IMPRESIÓN: Compatible con diagnóstico de referencia de artritis séptica esternoclavicular derecha, asociada a cambios inflamatorios y colecciones intramusculares regionales. Derrame pleural bilateral, atelectasia bibasal. Ateromatosis aórtica y coronaria.